Informe de TC de tórax

Hallazgos:
Árbol traqueo-bronquial principal permeable. Impactaciones mucosas de la vía aérea distal. Leve dilatación de bronquios segmentarios de los lóbulos inferiores. Atelectasia del segmento medial del lóbulo medio y de parte del segmento anterior de lóbulo superior derecho, asociado a bronquiectasias en su espesor, observando bronquios segmentarios correspondientes permeables y sin lesiones endobronquiales evidentes. En el segmento posterior del lóbulo superior derecho se identifica nódulos centrolobulillares, algunos con distribución en “árbol en brote”. También se aprecian opacidades parcheadas en vidrio esmerilado peribronquiales en el segmento superior del lóbulo inferior izquierdo. No se observa imágenes de condensación ni nódulos sospechosos. Nódulo de 4 mm en el segmento superior del lóbulo inferior izquierdo. Superficies pleurales y pericardio sin alteraciones. Corazón de tamaño normal. Grandes vasos mediastínicos de trayecto y calibre normales. Tenue ateromatosis cálcica aortica, de la coronaria izquierda y de la subclavia izquierda. No se observan linfonodos mediastínicos aumentados de tamaño. Esqueleto torácico sin lesiones óseas traumáticas ni destructivas. Incidentalmente en los cortes de abdomen superior se identifica una lesión focal hepática del segmento VII , que mide 19 mm, de aspecto quístico simple. Cálculos de hasta 3 mm en el riñón izquierdo, no obstructivos.

Impresión:
Bronquiectasias bilaterales y atelectasia de aspecto crónico de los segmentos medial del lóbulo medio y anterior del lóbulo superior derecho. Signos de bronquiolitis del lóbulo superior derecho y opacidades en vidrio esmerilado en lóbulo inferior izquierdo, sugerentes de etiologia inflamatoria - infecciosa. Ateromatosis aortocoronaria.